INFORME DE TC DE TÓRAX

HALLAZGOS:
Árbol tráqueo-bronquial principal permeable. Tubo traqueal con el extremo distal a 32 mm de la carina. Focos de atenuación en vidrio esmerilado bilaterales, de distribución central y periférica, sin caracteres de especificidad y leve engrosamiento septal interlobulillar. Superficies pleurales y pericardio sin alteraciones. No se observa derrame pleural. Defecto de llene central en las ramas arteriales para los segmentos basales posterior y lateral del lóbulo inferior derecho. Otro defecto de llene en la rama arterial para el segmento anterior del lóbulo superior izquierdo. Grandes vasos mediastínicos de trayecto y calibre normales. Tronco de la arteria pulmonar de calibre normal, mide 27 mm a nivel de la bifurcación. Ateromatosis cálcica aórtica. Catéter venoso central yugular derecho con el extremo distal en la unión cavo-atrial. Corazón de tamaño normal, con una relación VD/VI menor a 1. No se observa linfonodos mediastínicos aumentados de tamaño. Fracturas de los arcos anteriores de las terceras y cuartas costillas bilaterales. El resto del esqueleto torácico no presenta otras lesiones traumáticas ni destructivas. Espondilosis dorsal.

IMPRESIÓN DIAGNÓSTICA:
Focos de atenuación en vidrio bilaterales, indeterminados.Puede corresponder a neumonía multifocal.El engrosamiento septal puede traducir componente congestivo asociado. Tromboembolia pulmonar aguda en las ramas arteriales para los segmentos basales posterior y lateral del lóbulo inferior derecho y dudoso en la rama para el segmento anterior del lóbulo superior izquierdo, sin signos de sobrecarga ventricular derecha.